TC de tórax

Hallazgos:
Árbol traqueo bronquial principal permeable. No se observa focos de condensación. Opacidades reticulares y en vidrio esmerilado en la región medial de los lóbulos superiores y segmento superior del lóbulo inferior izquierdo, asociadas a bronquiolectasias por tracción y leve retracción del parénquima adyacente. Dos nódulos en vidrio esmerilado pulmonares izquierdos menores de 5 mm. Opacidad nodular alargada de 6 mm en segmento superior del lóbulo inferior izquierdo. No se observa derrame pleural. Corazón de tamaño normal. Grandes vasos mediastínicos de tamaño normal. No se observan linfonodos mediastínicos mayores a 10 mm. Esqueleto óseo sin lesiones destructivas. Imagen focal hepática hipodensa de 7 mm en segmento VIII, que pudiera corresponder a quiste.

Impresión:
Cambios fibróticos en lóbulos superiores y lóbulo inferior izquierdo, posiblemente post actínicos. Pequeña opacidad nodular pulmonar izquierda de naturaleza indeterminada.